Informe de TC de tórax
Hallazgos: Examen técnicamente adecuado, con buena opacificación de la arteria pulmonar y sus ramas. No se observan defectos de llene en el árbol arterial pulmonar compatibles con trombos. Tronco de la arteria pulmonar de 25 mm de diámetro. Cámaras cardiacas de tamaño conservado, con relación VD/VI menor 1. Aorta de calibre y trayecto conservado. Placas calcificadas aorticas. No se observan linfonodos mediastínicos aumentados de tamaño. Superficies pleurales y pericardio sin alteraciones. Árbol traqueo-bronquial principal permeable. Bronquiectasias cilíndricas bilaterales. Múltiples áreas parcheadas perilobulillares de condensación-vidrio esmerilado, de predominio hacia el tercio medio-basal de ambos campos pulmonares. Aumento de espesor de los septos interlobulillares. No se observan nódulos sospechosos. Esqueleto torácico sin lesiones traumáticas ni destructivas evidentes.
Impresión: Examen sin evidencias de tromboembolismo pulmonar. Enfermedad pulmonar intersticial difusa. Considerar dentro del diagnostico diferencial neumonía organizada (COP). No es posible descartar compromiso inflamatorio-infeccioso agudo. Algunos signos de edema pulmonar. Ateromatosis aortica calcificada